Informe de TC de tórax
Hallazgos: Ha desaparecido un nódulo de 4 mm. en el segmento lingular inferior. Ha desaparecido un nódulo de 3 mm. en el segmento medial del lóbulo medio. Ha desaparecido un nódulo de 3 mm. en el segmento anterior del lóbulo superior derecho. Ha desaparecido un nódulo de 2 mm. en el segmento ápico posterior del lóbulo superior izquierdo. Ha aparecido un nódulo 2 mm. de diámetro en este mismo segmento. Ha aparecido pequeño nódulo de 2 mm. de diámetro en el segmento superior del lóbulo inferior derecho en situación paracisural. Ha aparecido pequeño nódulo de 2 mm. en el segmento lingular superior. Nódulo de 4.5 mm. de diámetro en el segmento basal antero-medial del lóbulo inferior izquierdo sin cambios con respecto a TAC previo. Nódulo calcificado de 4 mm. en el segmento ápico posterior del lóbulo superior izquierdo sin cambios. Las estructuras vasculares mediastínicas no presentan alteraciones. No se observa linfonodos aumentados de tamaño. Cámaras cardíacas de tamaño normal. Catéter de quimioterapia en vena cava superior. Cámaras cardíacas de tamaño normal. No se observa lesiones en el esqueleto visible. Nódulo tiroídeo izquierdo hipodenso de 15 mm. de diámetro.
Impresión: Nódulo calcificado de aspecto residual en el lóbulo superior izquierdo sin variaciones. Desaparición de varios nódulos pulmonares pre-existentes y aparición de al menos 3.